HALLAZGOS: Árbol tráqueo-bronquial principal permeable. Grandes vasos mediastínicos de trayecto y calibre normal. Aterosclerosis aórtica y coronaria. Pulmones bien insuflados, se observan 2 bulas en segmentos apico-posterior y basal posterior izquierdo. Sin nódulos ni signos de condensación. No se observa derrame pleural. Se observan linfonodos mediastínicos e hiliares que miden hasta 7 mm, los del hilio izquierdo calcificados. Corazón de tamaño normal. Lesión de aspecto quístico renal derecha.
IMPRESIÓN DIAGNÓSTICA: Dos pequeñas bulas en segmentos ápico-posterior y basal posterior izquierdos. Ateromatosis aórtica y coronaria. Lesión de aspecto quístico renal derecha.